TC de tórax
Descripción de hallazgos: Àrbol traqueobronquial principal permeable. Aorta de calibre normal en todos sus segmentos torácicos. No se observan defectos de llene en el árbol arterial pulmonar principal y ramas segmentarias compatibles con trombos. Restante grandes vasos mediastínicos de trayecto y calibre normales. Parénquima pulmonar con extensos focos de relleno alveolar bilaterales y áreas de opacidad en vidrio esmerilado de distribución peribronquial, con compromiso predominante en zonas media y de lóbulos superiores. Superficies pleurales y pericardio sin alteraciones. No se identifica derrame pleural. Corazón de tamaño normal. No se observan linfonodos mediastínicos o hiliares aumentados de tamaño. Esqueleto torácico sin lesiones de aspecto traumático o infiltrativo evidentes.
Impresión diagnóstica: Hallazgos descritos pueden estar en contexto de hemorragia alveolar difusa dado antecedentes clínicos referidos.